Tomografía computada de tórax
Descripción de hallazgos: Árbol traqueo bronquial principal permeable. Grandes vasos mediastínicos de calibre y trayecto normal. Calcificaciones aórticas y coronarias. No se observa aumento de tamaño del nodulo del lóbulo inferior derecho. No se observa derrame pleural ni neumotórax. No se observa linfonodos mediastínicos aumentados de tamaño. Corazón de tamaño normal. No se observa derrame pericárdico. Nódulo tiroideo en el lóbulo izquierdo con diámetro máximo de 2.3 cm sin cambios.
Impresión diagnóstica: Pequeño nodulo pulmonar estable en tamaño.